Hallazgos:
Densidades reticulares corticales bilaterales, con predominio basal, asociadas a bronquiolectasias por tracción. No se observa panalización. Nódulo yuxta diafragmático de 10 mm de diámetro en el segmento basal lateral del lóbulo inferior derecho. Nódulo poligonal de 9 mm de diámetro en el segmento basal antero medial del lóbulo inferior izquierdo. Nódulo periférico de 12 mm de diámetro en el segmento basal lateral del lóbulo inferior izquierdo. Nódulo paracisural de 5 mm de diámetro en el segmento superior del lóbulo inferior izquierdo. Cámaras cardíacas discretamente aumentadas de tamaño. Calcificaciones en arterias coronarias y aorta.

Impresión:
Enfermedad pulmonar difusa con elementos de fibrosis. Por la ausencia de panal, puede corresponder a tanto a UIP como NSIP fibrosa Nódulos pulmonares de naturaleza indeterminada, sin cambios con respecto a examen previo Ateromatosis cálcica aórtica y coronaria.